Hallazgos: Árbol tráqueo bronquial principal permeable. No se observa imágenes de condensación ni nódulos mayores de 4 mm. Superficies pleurales y pericardio sin alteraciones. Corazón de tamaño normal. Grandes vasos mediastínicos de calibre y trayecto normales. No se observa linfonodos mediastínicos mayores a 10 mm. Esqueleto torácico sin lesiones traumáticas ni destructivas.
Impresión: Sin evidencias de diseminación intratorácica.